INFORME DE TC DE TÓRAX
HALLAZGOS: Vía aérea principal permeable. No se observa focos de condensación. Engrosamiento pleural apical bilateral simétrico, sin variaciones. Pequeños nódulos subpleurales en los lóbulos superiores y otros pequeños nódulos sólidos de distribución aleatoria en lóbulo medio, lóbulo inferior derecho y lóbulo inferior izquierdo de hasta 4 mm, también estables. No han aparecido otros nódulos. No se observa derrame pleural. Grandes vasos mediastínicos permeables. El tronco arterial pulmonar mide 30 mm. Corazón levemente aumentado de tamaño. No se observa derrame pericárdico. No se identifica adenopatías mediastínicas. Esqueleto torácico sin lesiones destructivas.
IMPRESIÓN DIAGNÓSTICA: Control Ca de colon, con estabilidad de los nodulos pulmonares.